TC DE TÓRAX

Antecedentes clínicos de neumonía en control. Se dispone de tomografía computada previa del 22 de mayo de 2018 para comparar. Tráquea y bronquios de calibre normal, permeables. Han desaparecido los focos de condensación nodulares visibles en examen previo y han aparecido imágenes de condensación lobulillares y rellene bronquiolar distal con patrón en árbol en brote en segmentos apical, anterior y posterior del lóbulo superior derecho. No hay evidencias de derrame pleural. Corazón de tamaño normal. Arteria pulmonar de calibre normal. Aorta de calibre y trayecto normales, con placa de ateroma calcificada las paredes. Vena cava superior y tronco vasculares supraaórticos calibre conservados. No se han agregado adenopatías mediastínicas ni axilares. Pared torácica conservada. No se ha agregado lesiones óseas. Cambios quirúrgico en cámara gástrica.

IMPRESIÓN:
Resolución de focos condensantes en lóbulo superior y lóbulo medio del pulmón derecho. Focos de condensación lobulillar e imágenes en árbol en brote sugerentes de bronquiolitis infecciosa.